INFORME DE TC DE TÓRAX
DESCRIPCIÓN DE HALLAZGOS: Adecuado contraste de la arteria pulmonar y sus ramas, no se observaron defectos de llenado que sugieran trombos. Tronco de la arteria pulmonar de calibre normal. Aorta permeable y de calibre normal. Corazón de tamaño conservado, no se observa derrame pericárdico. No se identificaron adenopatías ni derrame pleural. Hernias diafragmáticas posteriores bilaterales con contenido adiposo, sin signos de complicación. Leve aumento difuso de tamaño de la glándula tiroides. Leve ascenso de la cúpula frénica izquierda. Vía aérea principal permeable, de calibre normal. Bronquiolectasia aislada en el segmento basal anteromedial del lóbulo inferior izquierdo. No se observa focos de condensación ni nódulos pulmonares de carácter sospechoso. Muy tenue vidrio esmerilado difuso en el lóbulo inferior izquierdo. Sin lesiones óseas de carácter agresivo.
IMPRESIÓN DIAGNÓSTICA: Sin evidencias de tromboembolismo pulmonar. Tenue vidrio esmerilado en el lóbulo inferior izquierdo, inespecífico, pudiera ser de origen inflamatorio. Bocio leve.